TC de tórax

Hallazgos:
Árbol tráqueo-bronquial principal permeable. Grandes vasos mediastínicos de trayecto y calibre normal. Ateromatosis cálcica de aorta y de arterias coronarias. Enfisema centrolobulillar difuso bilateral. Osteofitos vertebrales derechos con fibrosis secundaria en el parénquima pulmonar adyacente. Bandas parenquimatosas bibasales de aspecto cicatricial. Se observa al menos 9 nódulos pulmonares bilaterales no mayores de 6 mm, uno de ellos en vidrio esmerilado de 6 mm en el segmento anterior del lóbulo superior derecho. No se observa derrame pleural. No se observa linfonodos mediastínicos aumentados de tamaño. Corazón de tamaño normal. Aumento de tamaño y aspecto heterogéneo del lóbulo tiroideo izquierdo y pequeño nódulo anterior al cartílago tiroides de 10 mm, los que se sugiere estudiar dirigidamente con ecotomografia.

Impresión:
Enfisema pulmonar. Nódulos pulmonares bilaterales de aspecto indeterminado, los que se sugiere controlar, particularmente aquel con atenuación en vidrio esmerilado.